HALLAZGOS:
Examen técnicamente adecuado, con buena opacificación de la arteria pulmonar y sus ramas. Defecto de llene central en la arteria pulmonar derecha, con extensión hacia ramas arteriales para el segmento posterior del lóbulo superior derecho y de la rama para el lóbulo inferior derecho, compatible con trombo. Tronco de la arteria pulmonar de 31 mm de diámetro. Relación AP/Aorta menor de 1. Cámaras cardiacas de tamaño conservado, con relación VD/VI < 1. Grandes vasos mediastínicos de calibre y trayecto conservado. No se observan linfonodos mediastínicos aumentados de tamaño. Pericardio sin alteraciones. Derrame pleural izquierdo laminar. Árbol traqueo-bronquial principal permeable. Pulmones sin imágenes de condensación. Pequeño nódulo de 3 mm en el lóbulo medio y otro en el lóbulo inferior izquierdo. Esqueleto torácico sin lesiones infiltrativas ni destructivas evidentes. Cambios degenerativos en columna dorsal.. Pequeña hernia hiatal por deslizamiento. Lesión de estirpe lipomatosa en el músculo subescapular derecho.

IMPRESIÓN:
Tromboembolismo pulmonar central de la rama pulmonar derecha, con extensión a ramas segmentarias ipsilaterales, de aspecto reciente y sin signos de sobrecarga del VD, Pequeña hernia hiatal.